Tomografía computada de tórax

Hallazgos:
Árbol tráqueo-bronquial principal permeable. Discreto ascenso del hemidiafragma izquierdo. Condensación y atelectasia parcial del lóbulo inferior izquierdo, segmento basal posterior del lóbulo inferior derecho y segmento lingular inferior. Mínimo enfisema paraseptal bilateral. Leve derrame pleural bilateral. No se observa neumotórax. Grandes vasos mediastínicos de calibre normal. Ateromatosis cálcica aórtica. Corazón aumentado de tamaño. No se observa derrame pericárdico. Válvula protésica aórtica. No se observa linfonodos mediastínicos aumentados de tamaño. Lóbulo tiroideo izquierdo aumentado de tamaño con un nódulo heterogéneo de 17 mm. Pequeña hernia hiatal por deslizamiento. Imágenes escleróticas de hasta 7 mm en cuerpo vertebral T6 y arcos costales posteriores izquierdos 5to y 12mo, inespecíficas. Fracturas costales derechas de aspecto antiguo. Alambres de esternotomía continuos. Corchetes metálicos en plano cutáneos en línea media.

Impresión:
Condensación y atelectasia parcial de lóbulos inferiores y língula. Derrame pleural bilateral leve. Enfisema pulmonar leve. Cardiomegalia. Ateromatosis cálcica aórtica. Nódulo tiroideo izquierdo.